Tomografía computada de tórax
Descripción de hallazgos: Árbol traqueo-bronquial principal permeable. Opacidades mal definidas principalmente en vidrio esmerilado y algunas condensantes bilaterales, de ubicación tanto peribroncovascular como periférica. Atelectasia subsegmentaria del segmento basal lateral del lóbulo inferior derecho y de los segmentos basales posterior y lateral del lóbulo inferior izquierdo. Superficie pleural y pericardio sin alteraciones. Corazón de tamaño normal. Grandes vasos mediastínicos de calibre y trayecto conservado. No se observan linfonodos mediastínicos aumentado de tamaño. Esqueleto torácico sin lesiones traumáticas ni infiltrativas evidentes. Vesícula biliar distendida, con múltiples cálculos calcificados.
Impresión: Opacidades en vidrio esmerilado y algunas condensantes bilaterales compatibles con patrón de probable COVID-19. Atelectasias subsegmentarias bibasales. Colecistolitiasis.